Tomografía computada de tórax
Hallazgos: Vía aérea principal permeable. No se observa focos de condensación ni nódulos pulmonares sospechosos. No se observa derrame pleural. El tronco arteria pulmonar mide 30 mm. Aorta torácica de calibre conservado, presenta placas de ateroma calcificadas parietales, con compromiso de la aorta ascendente proximal, arco aórtico y aorta descendente. No se observa placas calcificadas en la aorta ascendente distal. Corazón de tamaño normal. Calcificaciones coronarias. Linfonodos mediastínicos de tamaño normal, algunos con calcificaciones. Tiroides pequeña, heterogénea, con nódulo hipodenso en el lóbulo izquierdo. Catéter central derecho con extremo distal en vena cava superior. Esqueleto torácico sin lesiones destructivas.
Impresión: Ateromatosis aortocoronaria.